TC DE TÓRAX
HALLAZGOS: Examen técnicamente adecuado, con buena opacificación de la arteria pulmonar y sus ramas. No se observan defectos de llene en el árbol arterial pulmonar compatibles con trombos. Cámaras cardiacas de tamaño conservado, con relación VD/VI < 1. Tronco de la arteria pulmonar aumentado de calibre, mide de 32 mm de diámetro. Aorta torácica con cambios ateromatosos y leve dilatación de la raíz aórtica. Aterosclerosis coronaria Árbol traqueo-bronquial principal permeable. Leve progresión de los signos de enfermedad pulmonar intersticial en especial hacia las bases, caracterizados por reticulado, bronquiectasias por tracción y panalización. Los focos de ocupación del espacio aéreo en la región superior son de similares características. Estas alteraciones predominan en el pulmón izquierdo. No se observan nódulos pulmonares sospechosos. No hay derrame pleural. No se observan linfonodos mediastínicos mayores de 10 mm. Pericardio sin alteraciones. Neumotórax laminar izquierdo tabicado y mínimo neumomediastino.
IMPRESIÓN: Examen sin evidencias de tromboembolismo pulmonar. Enfermedad pulmonar intersticial asimétrica, mayor a izquierda, con leves signos de progresión. Neumotórax laminar tabicado izquierdo y mínimo neumomediastino.